TC DE TÓRAX

DESCRIPCIÓN DE HALLAZGOS:
Árbol traqueo-bronquial principal permeable. leve a moderado enfisema paraseptal, más evidentes que en estudio previo. Patrón de atenuación en vidrio esmerilado difuso, de predominio hacia las bases, asociado a opacidades reticulares intralobulillares de predominio periférico, de menor cuantía que en examen previo. No se observan nódulos parenquimatosos sospechosos. Imagen quística de 7 mm en el segmento superior del lóbulo inferior derecho sin variaciones. Atelectasias subsegmentarias bibasales y en língula. Derrame pleural laminar basal izquierdo. Pericardio sin alteraciones. Corazón de tamaño normal. Grandes vasos mediastínicos de trayecto y calibre normales. No se observan linfonodos mediastínicos aumentados de tamaño. Esqueleto torácico sin lesiones traumáticas ni infiltrativas evidentes. Incidentalmente se observa cálculo renal derecho.

IMPRESIÓN DIAGNÓSTICA:
Vidrio esmerilado y opacidades reticulares intralobulillares bilaterales que sugieren infección por germen oportunista, de menor cuantía que en examen previo. Enfisema pulmonar más evidente que en estudio previo. Derrame pleural izquierdo laminar.